TC de tórax
Hallazgos: Árbol traqueo-bronquial principal permeable. Elevación del hemidiafragma izquierdo. No se observa focos de condensación. Persistencia de los nódulos pulmonares bilaterales sólidos, el mayor lobulado de 8 mm en el segmento lateral de lóbulo medio (imagen 188), sin cambios significativos. No han aparecido nuevos nódulos. Quistes enfisematoso en el lóbulo medio. Pericardio sin alteraciones. No se observa derrame pleural. Corazón con leve aumento de tamaño de la aurícula izquierda. Calcificaciones coronarias. Grandes vasos mediastínicos de trayecto y calibre normales. Placas de ateroma mixtas en la pared aórtica, algunas de superficie irregular. No se observa adenopatías mediastínicas. Esqueleto torácico sin infiltrativas evidentes. Secuela de fractura del 3er arco costal anterior izquierdo.
Impresión: Control de nódulos pulmonares, sin cambios significativos de tamaño. Resto sin variaciones.